Antecedentes clínicos: obs tumor mama izquierda en etapificación. Examen limitado por hipoinsuflación pulmonar y condiciones generales de la paciente.
Descripción de hallazgos: Tráquea y bronquios de calibre normal, permeables. Nódulo de 5 mm ubicación subpleural en segmento basal lateral del lóbulo inferior derecho (imagen 167). No se reconocen otras lesiones nodulares pulmonares ni áreas de condensación. No hay evidencias de derrame pleural. Corazón aumentado de tamaño, con dilatación leve de cavidades izquierdas. Calcificaciones en arterias coronarias. Aorta de calibre y trayecto normales, con placas de ateroma parcialmente calcificadas en las paredes. Engrosamiento parietal concéntrico aórtico de 2 mm en cayado, que se extiende a través de tronco vasculares supraaórticos y arterias carótidas comunes bilaterales. Ateromatosis de troncos vasculares supraaórticos, que no determina estenosis significativa. No se identifican adenopatías en mediastino. Adenopatías axilares izquierdas de hasta 14 mm, de contornos bien delimitados y estructura levemente heterogénea. Proceso expansivo mamario izquierdo, vascularizado de 4 cm, no adherido a planos profundos. No se identifican lesiones óseas destructivas.
Impresión: Proceso expansivo mamario izquierdo que corresponde a una lesión neoplásica de acuerdo a antecedentes clínicos. Adenopatías axilares izquierdas de carácter secundario. Pequeño nódulo basal derecho inespecífico. Engrosamiento parietal de troncos supraaórticos que podría estar determinado por algún grado de cambios inflamatorios de la pared.